TC de tórax
Descripción de hallazgos: Vía aérea principal permeable. No se observa focos de condensación. Opacidades reticulares y en vidrio esmerilado periféricas pulmonares bilaterales de predominio basal, con aisladas bronquiolectasias por tracción, sin panalización, que ya estaban presentes en estudio previo. Nódulo sólido de 3 mm en el segmento anterior del lóbulo superior derecho (imagen 123), sin cambios. Mínimo enfisema pulmonar centrolobulillar. No se observa derrame pleural. Grandes vasos mediastínicos permeables y de calibre normal. Calcificaciones parietales aórticas. Corazón de tamaño conservado. Calcificaciones en trayecto de las arterias coronarias. No se observa derrame pericárdico. No se observa adenopatías. Muy pequeña hernia hiatal por deslizamiento. Pequeño nódulo calcificado tiroideo izquierdo. Catéter reservorio en región pectoral derecha, con extremo distal de catéter en vena cava superior. Secuelas de fracturas costales anteriores a derecha. No se observa lesiones óseas infiltrativas.
Impresión: Pequeño nódulo pulmonar del lóbulo superior derecho, de naturaleza indeterminada, sin cambios. Signos de enfermedad pulmonar difusa, con algunos elementos de fibrosis, con patrón de posible UIP. Mínimo enfisema pulmonar. Ateromatosis aortocoronaria.